TC DE TÓRAX

HALLAZGOS:
No se observa foco de condensación. En el pulmón inferior izquierdo se observa impactación mucosa del bronquio del lóbulo inferior y de la mayoría de los bronquios segmentarios de este lóbulo. En el lóbulo inferior derecho se observa impactación mucosa solo de algunos bronquios segmentarios. Zonas de mayor densidad en los lóbulos inferiores por hipoinsuflación pulmonar. Tráquea permeable. Aorta de trayecto y calibre normal. Dilatación del tronco de la arteria pulmonar y de algunas ramas intrapulmonares. Corazón de tamaño normal. No se observa derrame pleural. No se observa derrame pericárdico.

IMPRESIÓN:
Impactación mucosa de bronquios de los lóbulos inferiores.